Tomografía computada de tórax

Hallazgos:
Tráquea y bronquios fuentes permeables, de calibre normal. Persiste nódulo en segmento lingular superior, que mide 3 mm, sin cambios (132). No se identifican otros nódulos, tampoco focos de condensación, derrame pleural ni neumotórax. Corazón de tamaño normal. Sin derrame pericárdico. Grandes vasos mediastínicos de trayecto y calibre conservado. El tronco de la arteria pulmonar mide 25 mm. No se observan linfonodos mediastínicos mayores de 10 mm. Esqueleto torácico sin lesiones traumáticas ni infiltrativas.

Impresión diagnóstica:
Sin evidencia de diseminación torácica.